Tomografía computada de tórax

Hallazgos:
Árbol traqueobronquial principal permeable. Parénquima pulmonar sin imágenes de condensación. Nódulo solido de 3 mm en el segmento basal posterior del LII (imagen 171) y nódulo de 2 mm en el segmento lateral del LM (imagen 110), posiblemente correspondan a impactaciones mucosas de la vía aérea distal. Nódulo poligonal pericisural con aspecto de linfonodo intrapulmonar en el segmento medial del LM (imagen 137). No se observa nódulos de carácter sospechoso. Superficies pleurales y pericardio sin alteraciones. Hernia hiatal, con ascenso del fondo y parte del cuerpo gástrico al tórax. Pequeña hernia de Bochdalek derecha. Corazón de tamaño normal. Grandes vasos mediastínicos de trayecto y calibre normales. No se observa linfonodos mediastínicos aumentados de tamaño. No se aprecia lesiones óseas traumáticas ni destructivas.

Impresión:
Hernia hiatal.